Tomografía computada de tórax

Hallazgos:
Árbol traqueo bronquial principal permeable. La lesión del LSD no presentan variación significativa respecto a estudio precedente. El nódulo del lóbulo superior izquierdo mide 20x 15 mm, sin variación respecto a examen previo No se han agregado nuevos nódulos pulmonares. Opacidades en vidrio esmerilado y en árbol en brote en LII . Linfonodos mediastínicos de predominio subcarinal, sin variación respecto a examen de referencia. Enfisema pulmonar. Ateromatosis aórtica y de tronco supra aórtico con estenosis leve del origen de carótida común y vertebral izquierdas. Corazón de tamaño normal. Derrame pericárdico leve sin variación a estudio previo. Reservorio para quimioterapia en pared torácica superior izquierda, extremo distal de catéter en vena cava superior. No se observa derrame pleural.

Impresión diagnóstica:
Control de neoplasia pulmonar, sin variacion significativa. Densidades en árbol en brote en LII compatibles con foco infeccioso.